INFORME DE TC DE TÓRAX

DESCRIPCIÓN DE HALLAZGOS:
Árbol traqueo-bronquial principal permeable. No se observan imágenes de condensación. Ya no se identifican los focos en vidrio esmerilado, descritos en examen previo. Estabilidad en tamaño de los nódulos pulmonares bilaterales, en particular, el nódulo pulmonar del segmento anterior del LSD de 4 mm (imagen 58), no muestra variaciones. Imágenes quísticas en LSI, sin cambios. Atelectasias subsegmentarias basales izquierdas. Superficies pleurales y pericardio sin alteraciones. Corazón y grandes vasos mediastínicos sin alteraciones. No se observan linfonodos mediastínicos aumentados de tamaño. Resto sin cambios.

IMPRESIÓN:
Control Ca de colon, sin cambios significativos respecto a examen previo.